Informe de TC de tórax
Descripción de hallazgos: Árbol tráqueo-bronquial principal permeable. Grandes vasos mediastínicos de trayecto y calibre normales. Pulmones bien insuflados, sin imágenes de condensación ni nódulos. No se observa derrame pleural. No se observa linfonodos mediastínicos aumentados de tamaño. Corazón de tamaño normal. Nódulos hipodensos tiroideos izquierdos de 7 y 3 mm.
Impresión: Examen sin evidencias de compromiso torácico secundario. Nódulos tiroideos izquierdos.